Informe de TC de tórax

Hallazgos:
Vía aérea principal permeable. No se observan focos de condensación. No se observa derrame pleural ni neumotórax. Grandes vasos mediastínicos de calibre y trayecto normales. Corazón de tamaño normal. Linfonodos mediastínicos de tamaño normal. Cambios de aspecto post quirúrgicos en la pared torácica anterior a nivel de la línea media, con signos de resección del cuerpo del esternón a nivel del tercio medio. Pequeña imagen focal hepática derecha hipodensa de 4 mm, que pudiera corresponder a quiste.

Impresión:
Cambios de aspecto post quirúrgicos en la pared torácica anterior a nivel de línea media.